Informe de TC de tórax

Descripción de hallazgos:
Se compara con tomografía del 13 de julio de 2015. Tubo traqueal bien posicionado, tráquea y bronquios principales permeables. Focos de condensación parcheados, mal delimitados que comprometen preferentemente lóbulos inferiores, mayor a izquierda, región perihiliar del pulmón derecho, asociado a opacidad en vidrio esmerilado y opacidades lineales irregulares la que predominan en lóbulos superiores, focos nodulares bien delimitados e hipodensos tras la inyección de contraste en LSD de 24 mm y en LII de 13 mm (imagen 40) , las lesiones pulmonares descritas han aumentado de tamaño respecto a estudio previo. Derrame pleural bilateral, de distribución dependiente, con espesor de hasta 25 mm, que ha aumentado con respecto a estudio previo. Pericardio fino y sin derrame. Corazón de tamaño normal. Vías venosas bilaterales con extremo distal en aurícula derecha. Aorta torácica, arteria pulmonar de calibre normales. No se demostró adenopatías mediastínicas. Sonda enteral por esófago torácico con extremo distal dirigido hacia abdomen.

Impresión:
Neumonía multifocal, de mayor extensión que en estudio previo. Focos nodulares, hipodensos, en ambos lóbulos superiores sugerentes de infección por hongos. Derrame pleural bilateral en aumento.